INFORME DE TC DE TÓRAX
HALLAZGOS: Árbol traqueobronquial principal permeable. Opacidades nodulares en vidrio esmerilado peribroncovasculares en pulmón derecho, en lóbulo superior y segmento basal lateral del LID. No se observa focos de condensación ni nódulos pulmonares sospechosos. Superficies pleurales y pericardio sin alteraciones. Corazón de tamaño normal. Calcificaciones coronarias. Grandes vasos mediastínicos de trayecto conservado. Calcificaciones parietales a nivel de arco aórtico, vasos supraaórticos y aorta abdominal. Linfonodos mediastínicos menores a 10 mm. Esqueleto sin lesiones destructivas. Nódulo hipodenso de 34 mm en riñón izquierdo, de aspecto quístico.
IMPRESIÓN: Opacidades nodulares en vidrio esmerilado pulmonares derechas que impresionan de origen inflamatorio. Ateromatosis de la aorta, arterias coronarias y troncos supraaórticos.